Tomografía computada de tórax

Hallazgos:
Examen con buena opacificación de la arteria pulmonar y sus ramas. No se observan defectos de llene en el árbol arterial pulmonar compatibles con trombos. Tronco de la arteria pulmonar de calibre normal, mide 26 mm de diámetro. Cámaras cardiacas de tamaño conservado, con relación VD/VI < 1. No se observa derrame pericárdico. Grandes vasos mediastínicos sin alteraciones. No se observan linfonodos mediastínicos aumentados de tamaño. Árbol traqueo-bronquial principal permeable. Condensaciones y bandas atelectásicas en ambos lóbulos inferiores. Moderado derrame pleural bilateral. Leve neumotórax bilateral. En la base del hemitórax izquierdo se observa una colección redondeada de 13 cms con nivel hidroaéreo y material de contraste en su interior, que rodea el trayecto del esófago distal En situación infradiafragmática se encuentra los cambios postquirúrgicos en relación a la fundoplicatura. El cuerpo gástrico se observa en posición normal. Se asocia leve neumomediastino y enfisema subcutáneo. Esqueleto torácico sin lesiones.

Impresión:
Examen sin evidencias de tromboembolismo pulmonar. Gran colección de contraste mediastínica en relacion a filtracion Cambios postquirúrgicos en relación a fundoplicatura. Leve neumomediastino y enfisema subcutáneo. Mínimo neumotórax bilateral. Moderado derrame pleural bilateral. Atelectasias bibasales.